Informe de TC de tórax

Descripción de hallazgos:
Árbol traqueo-bronquial principal permeable. Patrón reticular de distribución subpleural y con gradiente ápico basal, asociado a bronquiolectasias por tracción y áreas parchadas de vidrio esmerilado. No se observa panalización. El compromiso fibroso impresiona de discreta mayor cuantía respecto a estudio previo. Superficies pleurales y pericardio sin alteraciones. Corazón de tamaño normal. Grandes vasos mediastínicos de trayecto normal. Tronco de la arteria pulmonar mide 33 mm. Ateromatosis leve de aorta descendente. Linfonodo subaortico levemente aumentado de tamaño, mide 10mm de diámetro menor. Esqueleto torácico sin lesiones traumáticas ni infiltrativas evidentes. Nódulo tiroideo calcificado izquierdo de 5 mm, sin cambios.

Impresión:
Enfermedad pulmonar difusa fibrosante, con patrón de UIP, con signos de discreta progresión respecto a examen previo. Ateromatosis aórtica. Nódulo tiroideo izquierdo calcificado, sin cambios.